Informe de TC de tórax
Hallazgos: Árbol tráqueo-bronquial principal permeable. Desviación de la traquea a izquierda. Como variante anatómica arco aórtico a derecha, con emergencia de la arteria subclavia izquierda desde la porción distal del arco. Disminución de volumen del pulmón izquierdo, con imágenes de aspecto cicatricial apicales y clips quirúrgicos en el hilio ipsilateral. Enfisema centrolobulillar y paraseptal de predomino en lóbulo superior derecho. Nódulo central en el LSD adyacente a un bronquio subsegmentario. Nódulo de 4 mm en segmento medial del lóbulo medio. No se observa derrame pleural. No se observa linfonodos mediastínicos aumentados de tamaño. Corazón de tamaño normal. Ateromatosis de arterias coronarias. Tiroides aumentada de tamaño.
Impresión: Enfisema centrolobulillar y paraseptal Cambios post quirúrgicos de lobectomía superior izquierda. Pequeños nódulos pulmonares de naturaleza indeterminada. Ateromatosis de arterias coronarias. Como variante anatómica arco aórtico derecho con subclavia izquierda aberrante. Bocio difuso.